Informe de TC de tórax

Hallazgos:
Examen técnicamente adecuado, con buena opacificación de la arteria pulmonar y sus ramas. No se observan defectos de llene en el árbol arterial pulmonar compatibles con trombos. Tronco de la arteria pulmonar de 28 mm de diámetro. Cámaras cardiacas de tamaño conservado, con relación VD/VI < 1. Grandes vasos mediastínicos sin alteraciones. Pequeñas placas parietales calcificadas en aorta. No se observan linfonodos mediastínicos mayores de 10 mm. No se observa derrame pleural ni pericárdico. Árbol traqueo-bronquial principal permeable. Pulmones adecuadamente insuflados. Extensos focos en vidrio esmerilado panlobares, con algunas áreas de relleno alveolar basales bilaterales con este engrosamiento septal con aspecto empedrado.. Nódulo sólido subpleural en el segmento basal anteromedial del lóbulo inferior izquierdo, que mide 5 mm. sin imágenes de condensación ni nódulos. Esqueleto torácico sin lesiones. Cambios degenerativos en columna vertebral. Incidentalmente se identifica un nódulo suprarrenal izquierdo (imagen 280) de 15 mm. Esteatosis hepática.

Impresión:
Examen sin evidencias de tromboembolismo pulmonar. Hallazgos descritos son altamente sugerentes de neumonía por covid-19. Nódulo sólido en el lóbulo inferior izquierdo, inespecífico. Nódulo suprarrenal izquierdo, indeterminado. Esteatosis hepática.